Informe de TC de tórax
Hallazgos: Árbol tráqueo-bronquial principal permeable. No se observa focos de condensación. Pequeño nódulo de 3 mm en el segmento anterior del lóbulo superior izquierdo, sin cambios (imagen 52). Pequeña banda atelectásica en el segmento anterior del lóbulo superior derecho. Superficies pleurales y pericardio sin alteraciones. Corazón de tamaño conservado. Grandes vasos mediastínicos de trayecto y calibre conservados. Reservorio de quimioterapia en hemotórax derecho con catéter venoso con extremo distal en tronco venoso braquiocefálico derecho. Esqueleto torácico sin lesiones traumáticas ni sustitutivas. Cambios degenerativos de columna dorsal.
Impresión: Pequeño nódulo en el lóbulo superior izquierdo, sin cambios. Resto sin variaciones.